Informe de TC de tórax
Hallazgos: Vía aérea principal permeable. No se observa focos de condensación ni nódulos pulmonares sospechosos. Superficie pleural lisa, sin derrame. Grandes vasos mediastínicos de calibre conservado. Calcificaciones parietales aórticas. Corazón de tamaño normal. No se observa derrame pericárdico. Calcificaciones coronarias. Marcapasos en región subcutánea pectoral anterior izquierda, con extremos de electrodos en aurícula y ventrículo derechos. No se observa adenopatías ni colecciones mediastínicas. No se observa neumotórax ni neumomediastino. Nódulo calcificado tiroideo izquierdo. En ventana ósea, no se observa lesiones traumáticas de aspecto agudo ni infiltrativas. Pequeño puente óseo entre quinto y sexto arco costales anteriores derechos. Pequeña hernia hiatal por deslizamiento. Nódulos hipodensos renales derechos de aspecto quístico.
Impresión diagnóstica: Ateromatosis aortocoronaria. Pequeña hernia hiatal.